Antecedentes: Estudio de dolor subcostal.
Hallazgos: Árbol traqueobronquial principal permeable. No se observan focos de condensación ni nódulos pulmonares sospechosos. Corazón de tamaño normal. Grandes vasos mediastínicos, permeables y de calibre normal. Pericardio fino, sin derrame. Superficies pleurales sin alteraciones. Linfonodos mediastínicos, axilares e hiliares de tamaño normal. Esqueleto torácico sin lesiones de aspecto infiltrativo ni destructivo evidentes. Leves cambios degenerativos en columna dorsal.
Impresión diagnóstica: Estudio torácico sin hallazgos patológicos.